TOMOGRAFÍA COMPUTADA DE TÓRAX
DESCRIPCIÓN DE HALLAZGOS: Vía aérea principal permeable. No se observa imágenes de condensación. No se observa derrame pleural. Grandes vasos mediastínicos de calibre normal, con algunas placas de ateroma parietales aórticas parcialmente calcificadas y en tronco supraaórticos. Corazón de tamaño normal. No se observa derrame pericárdico. Linfonodos mediastínicos menores de 10 mm. Glándula tiroides levemente aumentada de tamaño y con algunas imágenes hipodensas en ambos lóbulos. Hernia hiatal por deslizamiento con fondo y parte del cuerpo gástrico ascendido al tórax. Hígado con numerosas imágenes focales hipodensas pequeñas Bazo aumentado de tamaño con lesiones focales en su espesor. Nódulos mamarios derechos de hasta 10 mm. Pequeña lesión lítica en humero derecho levemente expansiva que interrumpe la cortical.
IMPRESIÓN DIAGNÓSTICA: Ateromatosis cálcica aórtica y de troncos supraaórticos. Hernia hiatal con fondo y cuerpo gástrico en el tórax. Bocio nodular. Lesiones focales hepáticas y esplénicas. Esplenomegalia. Pequeña lesión lítica humeral derecha que pudiera corresponder a una localización secundaria. Nódulos mamarios derechos.